Tomografía computada de tórax

Hallazgos:
Árbol tráqueo bronquial principal permeable, con restos mucosos. Pulmones adecuadamente insuflados, sin áreas de condensación. Pequeños nódulos pulmonares no mayores de 3 mm, sin cambios al comparar con estudio anterior. No se observa derrame pleural ni pericárdico. No se observa neumotórax. No se identifican linfonodos mediastínicos aumentados de tamaño. Corazón de tamaño normal, grandes vasos mediastínicos de calibre y trayecto normales. No se observan lesiones óseas traumáticas ni destructivas, espondilosis dorsal.

Impresión:
Pequeños nódulos pulmonares sin cambios.